Descripción de hallazgos:
Artefacto de movimiento. Adecuado contraste de arteria pulmonar y ramas principales. Extensos defecto de llene compatibles con trombos que comprometen la arteria pulmonar derecha y se extienden a la rama lobar superior e interlobar. Otro defecto similar se identifica en una rama para el segmento basal anteromedial del lóbulo inferior izquierdo. Tronco de la arteria pulmonar de calibre normal, mide aproximadamente 22 mm. Corazón de tamaño conservado, con una relación VD-VI menor a 1. Leve engrosamiento pericárdico difuso. Aorta torácica permeable y de calibre normal. Linfonodo prevascular de 8 mm. Linfonodo paracardíaco derecho de 6 mm. Linfonodos hiliares derechos levemente aumentados de tamaño. Vía aérea principal permeable. Focos de relleno alveolar periféricos de base pleural, de densidad heterogénea, con áreas centrales hipodensas en el segmento anterior del lóbulo superior derecho, lateral del lóbulo medio y segmentos basales del lóbulo inferior derecho, rodeados de un tenue vidrio esmerilado. Opacidades peribroncovasculares y periféricas en vidrio esmerilado en el lóbulo inferior derecho. Algunos nódulos pulmonares de hasta 4 mm en el lóbulo inferior izquierdo. Leve derrame pleural derecho. Atelectasia parcial del lóbulo inferior ipsilateral asociada al derrame.

Impresión:
Tromboembolismo pulmonar central derecho y segmentario izquierdo sin signos de sobrecarga ventricular derecha. Focos de condensación heterogéneos periféricos derechos compatibles con infartos pulmonares. Opacidades en vidrio esmerilado pulmonares derechas que pueden corresponder a focos de hemorragia alveolar. Leve derrame pleural derecho. Leve engrosamiento pericárdico. Pequeños nódulos pulmonares izquierdos de naturaleza indeterminada. Algunos linfonodos mediastínicos e hiliares derechos levemente aumentados de tamaño.